DESCRIPCIÓN DE HALLAZGOS: Moderado neumotórax derecho, asociado a bulas apicales y enfisema paraseptal en forma bilateral. bilateral. Árbol tráqueo-bronquial principal permeable. Grandes vasos mediastínicos de trayecto y calibre normal. Pulmón izquierdo de menor volumen con respecto al contralateral, sin sombras de condensación ni nódulos. No se observa derrame pleural. No se observa linfonodos mediastínicos aumentados de tamaño. Corazón de tamaño normal.
IMPRESIÓN DIAGNÓSTICA: Moderado neumotórax derecho, asociado a bulas apicales y enfisema paraseptal en forma bilateral.